Informe de TC de tórax
Hallazgos: Vía aérea central permeable. Estructuras vasculares mediastínicas sin alteraciones. No se observa linfonodos mediastínicos de tamaño. No se observa linfonodos mediastínicos aumentados de tamaño. No se observan nódulos pulmonares sospechosos. En el segmento basal medial del VL derecho se observa un nódulo de 7 mm de diámetro adosado a la superficie pleural que capta intensamente el medio contraste (216 UH). Dos finas estructuras vasculares se dirigen y finalizan en el.
Impresión: Sin evidencias de diseminación intratorácica de su enfermedad. Imagen compatible con pequeño MAV en lóbulo inferior derecho.